Tomografía computada de tórax

Descripción de hallazgos:
Árbol traqueo-bronquial principal permeable. Pulmones adecuadamente insuflados, sin imágenes de condensación, con pequeñas bandas atelectásicas bibasales. Nódulo sólido de 4mm segmento medial de LM. Nódulo de 7 mm en el segmento basal posterior derecho y nódulo de 3 mm en el basal lateral derecho. Nódulo de 4 mm basal lateral izquierdo. Además se observan opacidades nodulares subpleurales bilaterales de aspecto benigno. Formación quística paracisural derecha de 9 mm. Superficies pleurales y pericardio sin alteraciones. Corazón de tamaño normal. Grandes vasos mediastínicos de trayecto y calibre normales. El tronco de la arteria pulmonar mide 25 mm. No se observan linfonodos mediastínicos aumentados de tamaño. Esqueleto torácico sin lesiones.

Impresión:
Pequeños nódulos pulmonares bilaterales de naturaleza indeterminada.